TC de tórax
Hallazgos: Árbol tráqueo-bronquial principal permeable. En particular no se observa imagen de estenosis en el sitio de anastomosis. Tronco de la arteria pulmonar mide 31 mm. Material de sutura a nivel de arteria pulmonar izquierda y ventrículo izquierdo. Disminución de volumen del pulmón derecho, donde se observa reticulo intralobulillar, asociado a bronquiectasias por tracción compatibles con fibrosis pulmonar, y áreas parchadas en vidrio esmerilado. Estas alteraciones predominan en la periferia y en la base pulmonar. Pulmón izquierdo adecuadamente insuflado, sin imágenes de condensación. En espiración se observan escasas zonas de mayor transparencia en el lóbulo inferior izquierdo, que no representan atrapamiento aéreo importante dado que el análisis cuantitativo revela un aumento de la atenuación de 200 UH. Linfonodos paratraqueales derecho de hasta 11 mm. Corazón de tamaño normal.
Impresión diagnóstica: Control de trasplante pulmonar izquierdo sin signos de complicación. Pulmón derecho disminuido de volumen con signos de fibrosis pulmonar.